TC de tórax
Hallazgos: Tráquea y árbol bronquial principal permeables. Mínima mejor insuflación del pulmón izquierdo. Se mantienen los focos de condensación bilaterales y de predominio periférico, algunos cavitados y otros con densidad heterogénea, sin cambios respecto a número y tamaño. No se han agregado nuevos focos de condensación. Leve derrame pleural bilateral, que ha disminuido a izquierda. Cambios post quirúrgicos de recambio valvular tricuspídeo. No se observa hemopericardio ni neumomediastino. Pequeña colección líquida laminar paracardíaca superior derecha sin cambios. Resto sin cambios significativos.